Tomografía computada de tórax
Hallazgos: Traquea y bronquios permeables. Engrosamiento bronquial bilateral. Dilatación bronquial cilíndricas y quísticas en el lóbulo medio y língula, asociado a imágenes de impactación mucosa de la vía aérea distal. Enfisema pulmonar sin cambios significativos. Zonas de disminución de la atenuación del parénquima, compatible con obstrucción de la vía aérea distal (bronquiolitis constrictiva). No se observan focos de condensación en este control. Superficies pleurales normales. Grandes vasos de trayecto y calibre conservado. Placa de ateroma calcificada en la pared aórtica y arterias coronarias. Leve cantidad de líquido pericárdico. Hernia hiatal por deslizamiento.
Impresión: Bronquiectasias. Enfisema pulmonar. Signos inflamatorios bronquiales y obstructivos de la vía aérea pequeña.